Tomografía computada de tórax

Descripción de hallazgos:
Marcado artefacto de movimiento. Vía aérea principal permeable. No se observan imágenes de condensación. Tenues opacidades en vidrio esmerilado en ambos lóbulos inferiores que impresionan dadas por el artefacto de movimiento e hipoinsuflación. No se observa derrame pleural ni neumotórax. Grandes vasos mediastínicos de trayecto y calibre normales. Corazón de tamaño normal. Linfonodos mediastínicos de tamaño normal. En algoritmo de reconstrucción óseo no se observan imágenes de fractura en el esqueleto torácico.

Impresión:
Examen sin hallazgos de significado patológico.